Informe de TC de tórax

Hallazgos:
Árbol traqueo-bronquial principal permeable. Leve engrosamiento bronquial y bronquiolar bilateral. Pulmones sin imágenes de condensación ni nódulos sospechosos. Incontables nódulos pulmonares centrolobulillares, con numerosas imágenes de árbol en brote que predominan en las regiones medias y superiores. Superficies pleurales y pericardio sin alteraciones. Corazón de tamaño normal. Grandes vasos mediastínicos de calibre y trayecto normales. No se observan linfonodos mediastínicos aumentados de tamaño. Esqueleto torácico sin lesiones traumáticas ni infiltrativas. HALLAZGOS: Incontables nódulos centrolobulillares en las regiones superiores con aspecto de una bronquiolitis infecciosa. Sugiere controlar.